HALLAZGOS: Examen técnicamente adecuado, con buena opacificación de la arteria pulmonar y sus ramas. No se observan defectos de llene en el árbol arterial pulmonar compatibles con trombos. Leve dilatación del tronco de la arteria pulmonar, mide 31 mm diámetro. Restantes grandes vasos mediastínicos sin alteraciones. Cámaras cardiacas de tamaño conservado, con relación VD/VI < 1. No se observan linfonodos mediastínicos aumentados de tamaño. No se identifica derrame pleural ni pericárdico. Vía aérea principal permeable. Focos de relleno alveolar periféricos en los lóbulos inferiores. De forma menos significativa, se aprecian opacidades en vidrio esmerilado en los lóbulos superiores, de distribución predominantemente periférica, asociado a algunos focos de relleno alveolar. Esqueleto torácico sin lesiones traumáticas ni destructivas.
IMPRESIÓN DIAGNÓSTICA: Examen sin evidencia de tromboembolismo pulmonar. Focos de relleno alveolar y vidrio esmerilado bilaterales, de aspecto inflamatorio-infeccioso. Dada su distribución y el contexto epidemiológico, se sugiere descartar infección por COVID-19. Leve dilatación del tronco de la arteria pulmonar.